Hallazgos:
Artefacto por movimiento respiratorio e hipoinsuflación. Árbol traqueo-bronquial principal permeable, con algunas secreciones en tráquea y bronquio fuente derecho. Pequeño nódulo pulmonar de 4 mm basal lateral inferior izquierdo sin cambios. No han aparecido nuevos nódulos. Derrame pleural leve bilateral, asociado a atelectasias segmentarias de lóbulos inferiores, que no ha variado significativamente. Corazón de tamaño normal. Calcificaciones en vasos coronarios. Pericardio fino, sin derrame. Aorta torácica de calibre conservado, con algunas placas de ateroma de superficie irregular y pequeña saliente de perfil el aspecto inferior del arco aórtico, sin cambios. Ateromatosis en el origen de los troncos supraaórticos. No se observa linfonodos mediastínicos mayores a 10 mm. Algunos linfonodos cervicales inferiores menores de 10mm. Se ha retirado el catéter yugular derecho. Sonda enteral con extremo distal infradiafragmático. Esqueleto torácico sin lesiones de agresivas.

Impresión diagnóstica:
Derrame pleural bilateral leve, sin cambios significativos. Resto del estudio sin nuevos hallazgos.